TC de tórax
Descripción de hallazgos: Examen técnicamente adecuado, con buena opacificación de la arteria pulmonar y sus ramas. No se observa defectos de llene en el árbol arterial pulmonar compatibles con trombos. Tronco de la arteria pulmonar de 26 mm de diámetro. Cámaras cardiacas de tamaño conservado, con relación VD/VI < 1. Grandes vasos mediastínicos sin alteraciones. Arterias braquiales de calibre conservado. No se observa linfonodos mediastínicos aumentados de tamaño. Superficies pleurales y pericardio sin alteraciones. Árbol traqueo-bronquial principal permeable. Bronquiectasias cilíndricas aisladas en el segmento apical del lóbulo superior derecho y en ambos lóbulos inferiores. No se identifica sin imágenes de condensación. Nódulo sólido subpleural en el segmento apicoposterior del lóbulo superior izquierdo (Imagen 53, serie 2). Atelectasias subsegmentarias bilaterales, de predominio en ambos lóbulos inferiores. Esqueleto torácico sin lesiones.
Impresión diagnóstica: Examen sin evidencias de tromboembolismo pulmonar. Nódulo sólido subpleural en el lóbulo superior izquierdo, inespecífico. Bronquiectasias cilíndricas del segmento apical de lóbulo superior derecho y en ambos lóbulos inferiores. Atelectasias subsegmentarias bilaterales.